Descripción de hallazgos:
Cambios postquirúrgicos de reemplazo de la raíz y válvula aórtica con prótesis biológica stentless. Se observa imagen de dehiscencia de la sutura proximal de la prótesis en su aspecto posterior y lateral derecho y varios puntos de discontinuidad de la prótesis tanto hacía anterior como posterior, con flujo de medio de contraste entre la prótesis y la raíz aórtica nativa, material hipodenso que probablemente representa trombosis parcial. El anillo valvular mide 29,9 mm x 25,8 mm, con un diámetro medio de 27,8 mm. El área valvular mide 6,17 cm². El perímetro del anillo es de 89,9 mm. Velos valvulares con apertura sistólica conservada, no calcificados, amplia desinserción del velo posterior. Distancia coronaria izquierda de de 12 mm y de CD 15 mm. Calcificaciones en raíz aórtica en relación a sitio quirúrgico. Área sino tubular, con sutura de prótesis valvular y aorta ascendente de 2.1 cm. Aorta ascendente de 3. 9 cm Placa de ateroma calcificadas en el cayado. Ateromatosis y elongación aortoilíaca bilateral leve. No se identifican áreas estenóticas ni acodaduras vasculares. El diámetro mínimo del eje ilio femoral derecho es de 8,3 mm y en el eje ilio femoral izquierdo 8,9 mm, ambos en segmento femoral común. Moderada tortuosidad ilio femoral derecha, con calcificación mínima. Leve tortuosidad ilio femoral izquierda con calcificación leve. Derrame pleural bilateral con espesor de 5 cm a derecha. Engrosamiento intersticial pulmonar que corresponde a fenómeno de congestión pulmonar. Sondas de marcapaso con extremo distal en aurícula derecha y ápex ventricular derecho.

Impresión:
Prótesis biológica de la raíz aórtica con dehiscencia proximal, desinserción de velo, y múltiples sitios de discontinuidad de su pared. Ateromatosis aortoilíaca, ejes íleo femorales de amplitud suficiente. Edema pulmonar intersticial, derrame pleural bilateral.